HALLAZGOS:
Árbol traqueo-bronquial principal permeable. Se observan defectos de llene que comprometen la rama lobar inferior de la arteria pulmonar derecha y la rama interlobar de la arteria pulmonar izquierda, con sus ramas segmentarias. Tronco de la arteria pulmonar de 28 mm de diámetro. Cámaras cardiacas de tamaño conservado, con relación VD/VI igual a 1. En el parénquima pulmonar se observan condensaciones de base pleural, en los segmentos superior y basal posterior del LID y basales lateral y posterior del LII, además de algunas atelectasias subsegmentarias. No observo nódulos mayores de 4 mm. No se identifica derrame pleural ni linfonodos mediastínicos aumentados de tamaño. Esqueleto torácico sin lesiones destructivas, con algunos cambios degenerativos multisegmentarios.

IMPRESIÓN:
Tromboembolismo pulmonar bilateral, de ramas lobares de ambas arterias pulmonares, asociado a focos de relleno alveolar que corresponden a infarto o hemorragia pulmonar. Leve dilatación del VD que sugiere algún grado de sobrecarga derecha.